TC DE TÓRAX
HALLAZGOS: Vía aérea principal permeable. No se observan focos de condensación. Nódulo del segmento basal posterior del lóbulo inferior derecho, de bordes poligonales, mide actualmente 8 mm, sin cambios significativos. Se identifica otros pequeños nódulos poligonales adosados a la superficie pleural, todos estables en tamaño. Superficies pleurales lisas. No se observa derrame pleural. Corazón de tamaño normal. Grandes vasos del mediastino de calibre normal. Linfonodos mediastínicos de tamaño normal. Esqueleto torácico sin alteraciones.
IMPRESIÓN: Nódulos pulmonares estables en tamaño. Sus características morfológicas son compatibles con linfonodos intrapulmonares.